Descripción de hallazgos: Árbol traqueo-bronquial principal permeable. Varios nódulos pulmonares bilaterales de distribución aleatoria, que comprometen los lóbulos superiores y los segmentos superiores de los lóbulos inferiores, de hasta 6 mm de diámetro, la mayoría de ellos cavitados, asociadas a algunas pequeñas imágenes quísticas pulmonares de pared gruesa, sin alteraciones del parénquima circundante. Muy tenues imágenes micronodulares en vidrio esmerilado periféricas en los lóbulos superiores, con aspecto de bronquiolitis respiratoria en relación con hábito tabáquico. No se identifican focos de condensación, masas ni nódulos de carácter sospechoso. Superficies pleurales y pericardio sin alteraciones. Corazón de tamaño normal. Grandes vasos mediastínicos de trayecto y calibre normales. No se observa linfonodos mediastínicos aumentados de tamaño. Esqueleto torácico sin lesiones traumáticas ni infiltrativas evidentes.
Impresión diagnóstica: Examen sin evidencias de diseminación de primario conocido. Los hallazgos descritos en el parénquima pulmonar son sugerentes de una histiocitosis de células de Langerhans.